HALLAZGOS: Árbol traqueo bronquial principal permeable. Enfermedad pulmonar intersticial difusa, caracterizada por áreas de retículo intra e inter lobulillar, de predominio periférico y en lóbulos inferiores, asociado a algunas bronquiolectasias por tracción. No se observan áreas de panalización. Discreta disminución de las opacidades en vidrio esmerilado de los lóbulos inferiores. Persiste nódulo subpleural del segmento apical del lóbulo superior derecho de 4 mm, estable con respecto a examen previo. Pequeño nódulo poligonal basal posterior del LII, sin cambios. No se observan nódulos sospechosos. Material de sutura en el pulmón derecho. No se observan imágenes de condensación, derrame pleural ni neumotórax. Superficies pleurales sin lesiones. Corazón de tamaño normal con stent en arteria descendente anterior. Grandes vasos mediastínicos de calibre y trayecto normales, la aorta ascendente mide 33 mm y el tronco de la arteria pulmonar mide 22 mm. No se observan linfonodos mediastínicos aumentados de tamaño. Esqueleto torácico sin lesiones destructivas. Fractura de aspecto antiguo del sexto arco costal anterior izquierdo. Irregularidad de la apófisis espinosa de L3, inespecífica Pequeña calcificación en el seno renal izquierdo menor a 2 mm, no obstructiva.
IMPRESIÓN DIAGNÓSTICA: Enfermedad pulmonar intersticial difusa con elementos de fibrosis, estable con respecto a examen previo. Nefrolitiasis izquierda no obstructiva.